Informe de TC de tórax

Hallazgos:
Tráquea y bronquios principales de calibre normal, permeables. No se han agregado lesiones nodulares pulmonares ni áreas de condensación. Nódulos no mayor de 2 mm bilaterales sin variación. Quiste pulmonar aislado lóbulo inferior izquierdo Atelectasias subsegmentarias en lóbulo superior derecho, língula y lóbulo inferior izquierdo sin variación. No hay evidencias de derrame pleural. Corazón de tamaño y configuración normales. Arteria pulmonar de calibre normal. Aorta de calibre y trayecto normales. Tronco vasculares supraaórticos de calibres normales. No se identifican adenopatías mediastino ni retrocrurales. No se han agregado lesiones óseas.

Impresión:
Control Ca testicular. Examen sin evidencias de diseminación en el tórax.